TC de tórax
Descripción de hallazgos: Árbol traqueal y bronquial principal permeable. Leve engrosamiento de las paredes bronquiales bilateral. No se observa focos de condensación. Nódulos pulmonares bilaterales, algunos de ellos subpleurales, El que previamente presentaba mayor tamaño (18 mm) en el lóbulo superior izquierdo actualmente mide 6 mm. Los restantes nódulos muestran similar tamaño que en examen previo, aunque menor densidad. No han apercibo nuevos nódulos. Alteración de la densidad del parénquima pulmonar bilateral, con tenue patrón de atenuación en “mosaico”. No se observa derrame pleural. Áreas de engrosamiento pleural apicales bilaterales y calcificaciones pleurales nodulares basales izquierdas, de aspecto residual. Grandes vasos mediastínicos de trayecto y calibre conservados. Adenopatías hiliares y mediastínicas de similar tamaño que en estudio previo. Corazón de tamaño normal. Calcificaciones en arterias coronarias y en plano valvular mitral. Pequeñas imágenes escleróticas en cuerpos vertebrales dorsales y 8vo arco costal izquierdo sin cambios. Reservorio de quimioterapia en pared torácica anterior izquierda con catéter con extremo en aurícula derecha. Pequeña hernia hiatal por deslizamiento.
Impresión: Nódulos pulmonares bilaterales con significativa disminución de tamaño de uno de ellos. No han aparecido nuevos nódulos. Adenopatías mediastínicas e hiliares y lesiones escleróticas óseas sin cambios respecto a examen previo. Patrón de atenuación en mosaico pulmonar que pudiera estar dado por enfermedad de la vía aérea. Ateromatosis coronaria.